Tomografía computada de tórax
Hallazgos: Árbol traqueo-bronquial principal permeable. Tenue patrón de atenuación en mosaico en los lóbulos inferiores, con escasas imágenes de atrapamiento aéreo en las imágenes en espiración. No se observan imágenes de condensación Quiste de contenido aéreo en el LID de 40 mm de diámetro , con pared que mide hasta 3 mm de grosor. Nódulo calcificado de 4mm de diámetro en el segmento lateral del LM, de aspecto benigno. Superficies pleurales y pericardio sin alteraciones. Corazón de tamaño normal. Grandes vasos mediastínicos de trayecto y calibre normales. No se observan linfonodos mediastínicos aumentados de tamaño.
Impresión: Tenue patrón en mosaico y áreas de atrapamiento aéreo en los lóbulos inferiores, que pueden traducir enfermedad de la vía aérea periférica. Bula en LID. Por su pared discretamente engrosada se sugiere controlarla.